Descripción de hallazgos: Tráquea y bronquios principales permeables. Pequeñas bronquiectasias cilíndricas del segmento medial del lóbulo medio, sin cambios. No han aparecido focos de condensación ni nódulos pulmonares. Tampoco hay presencia de derrame pleural. Grandes vasos mediastínicos de calibre y trayecto conservado. Leve ateromatosis del cayado aórtico. Leve dilatación de arterias bronquiales hasta 3 mm. Corazón de tamaño conservado. No se identifica derrame pericárdico. No se observa adenopatías hiliares, mediastínicas ni axilares. Tiroides heterogénea con nódulos bilaterales. No han aparecido lesiones óseas traumáticas ni destructivas.
Impresión: Ateromatosis aórtica. Bocio nodular.